Tomografía computada de tórax
Hallazgos: Traquea y bronquios principales permeables y de calibre conservado. En las regiones posteriores e inferiores de ambos pulmones se observa un patrón parenquimatoso de aspecto reticular caracterizado por la presencia de opacidades lineales de predominio sub pleural, y bronquiolectasias por tracción, compatible con una leve enfermedad pulmonar intersticial, sin atributos de especificidad. No se visualizan focos de condensación. Aumento de densidad en vidrio esmerilado posterior secundario a fenómenos hipoventilatorio, que cambian con la posición en prono. No observo nódulos pulmonares. Superficies pleurales normales. Grandes vasos de configuración y calibre conservado. Ateromatosis aórtica y de arterias coronarias. Corazón de tamaño normal. No se observan linfonodos hiliares o mediastínicos aumentados de tamaño. Glándulas supra renales normales.
Impresión: Signos de leve enfermedad pulmonar intersticial, sin atributos de especificidad. Ateromatosis aórtica de arterias coronarias.